TOMOGRAFÍA COMPUTADA DE TÓRAX

HALLAZGOS:
Examen técnicamente insuficiente, con escasa opacificación de la arteria pulmonar y sus ramas, en éstas condiciones, no se observan defectos de llene en el árbol arterial pulmonar compatibles con trombos. Tronco de la arteria pulmonar de 36 mm de diámetro. Cámaras cardiacas de tamaño conservado, con relación VD/VI < 1. Grandes vasos mediastínicos de trayecto y calibre habitual. No se observan linfonodos mediastínicos aumentados de tamaño. Superficies pleurales y pericardio sin alteraciones. Árbol traqueo-bronquial principal permeable. Atelectasias de los segmentos basales posteriores de ambos lóbulos inferiores. En las porciones visibles del abdomen se identifica una lesión nodular suprarrenal izquierda de 18 mm. Esqueleto torácico sin lesiones de aspecto agresivo.

IMPRESIÓN:
Examen técnicamente limitado, en éstas condiciones no se observan imágenes sugerentes de tromboembolismo pulmonar. Dilatación del tronco de la arteria pulmonar. Atelectasias bibasales. Nódulo suprarrenal izquierdo, indeterminado.